TC de tórax
Hallazgos: Árbol tráqueo-bronquial principal permeable. Engrosamiento del intersticio peribronquial a derecha y en LSI. No se observan imágenes de condensación. En parénquima evaluable de identifican nódulos de 5, 4 y 2 mm en segmento basal anterior del LID (imágenes 236, 226 y 229). Nódulo de 4 mm en segmento anterior del LSD (imagen 167). Engrosamiento septal liso apical bilateral y basal derecho. Atelectasia completa del segmento medial del lóbulo medio. Atelectasia pasiva de segmentos basal lateral y posterior del LID. Trazas de enfisema centroacinar. Moderado derrame pleural derecho. Corazón de tamaño normal. Calcificaciones en plano valvular aórtico. Leve derrame pericárdico. Grandes vasos mediastínicos de trayecto y calibre normales. Placas cálcicas parietales aórticas. Adenopatías retrocurales bilaterales de hasta 13 mm, epipericárdicas derechas de hasta 11 mm, hiliar derecha de 11 mm, cadena mamaria interna derecha de 6 mm. Linfonodos prominentes axilares de hasta 17 mm y supraclavicular izquierdo de 7 mm. No se identifican lesiones óseas de aspecto agresivo.
Impresión diagnóstica: Adenopatías retrocurales, epipericárdicas, cadena mamaria interna e hiliar derechas de aspecto secundario. Signos de congestión linfática mayores a derecha. Nódulos pulmonares derechos, posiblemente en igual contexto. Moderado derrame pleural derecho. Leve derrame pericárdico. Atelectasia segmentaria medial del LM. Atelectasia pasiva parcial del LID. Mínimo enfisema pulmonar. Degeneración esclerótica valvular aórtica. Ateromatosis aórtica.